Informe de TC de tórax
Hallazgos: Examen técnicamente adecuado, con buena opacificación de la arteria pulmonar y sus ramas. No se observan defectos de llene en el árbol arterial pulmonar compatibles con trombos. Tronco de la arteria pulmonar de 24 mm de diámetro. Cámaras cardiacas de tamaño conservado, con relación VD/VI < 1. Restante vasos mediastínicos de calibre normal, permeables. Moderado nerumotórax bilateral, de mayor cuantía a derecha, con atelectasia pasiva de los segmento posteriores de los lóbulos inferiores y de menor magnitud de los lóbulos superiores. Leve enfisema paraseptal y centrolobulillar bilateral, sin identificar bulas. Leve derrame pleural bilateral. Tráquea y bronquios principales permeables, de calibre normal. No se observan linfonodos mediastínicos aumentados de tamaño. No se observa derrame pericárdico. Cambios post quirúrgicos en mediastino anterior, caracterizados por presencia moderada cantidad de líquido, burbujas aéreas y enfisema en la pared torácica adyacente. No se observan colecciones evidentes. Esófago de aspecto conservado. Suturas de estereotomía aparentemente indemnes. Elemento tubular fino en mediastino anterior con exteriorización a nivel de epigastrio.
Impresión diagnóstica: Examen negativo para tromboembolismo pulmonar. Moderado neumotórax bilateral. Leve derrame pleural bilateral. Atelectasia de los segmentos posteriores de ambos campos pulmonares. Leve enfisema pulmonar. Cambios postquirúrgicos en mediastino anterior, con moderada cantidad de liquido en mediastino anterior con algunas burbujas de aire en su interior.